Informe de TC de tórax
Hallazgos: Examen técnicamente adecuado, con buena opacificación de la arteria pulmonar y sus ramas. No se observan defectos de llene en el árbol arterial pulmonar compatibles con trombos. Tronco de la arteria pulmonar de 28 mm de diámetro. Cámaras cardiacas de tamaño conservado, con relación VD/VI < 1. Aorta elongada. Ateromatosis calcificada aórtica y origen de troncos supraaórticos. El resto de los grandes vasos mediastínicos sin alteraciones. No se identifican adenopatías mediastínicas. No se observa derrame pleural ni pericárdico. Árbol traqueo-bronquial principal permeable. Engrosamiento intersticial irregular apical bilateral, asociado a algunas bronquiectasias a derecha, que impresionan de aspecto secuelar. Opacidades parcheadas en vidrio esmerilado bilaterales, en contexto de imágenes en hipoinsuflación. Atelectasias subsegmentarias en el lóbulo inferior izquierdo y língula. Signos de enfisema paraseptal basal derecho. No se identifican lesiones óseas destructivas
Impresión diagnóstica: Examen sin evidencias de tromboembolismo pulmonar. Cambios de aspecto secuelar en ambos lóbulos superiores. Ateromatosis calcificada aórtica y origen de troncos supraaórticos Atelectasias subsegmentarias en lóbulo inferior izquierdo y língula Signos de enfisema pulmonar a derecha.